Descripción de hallazgos: Se cuenta con examenes previos del 2010 para comparar. Los nódulos pulmonares compatibles con metástasis han desaparecido. No han aparecido nuevos nódulos pulmonares, masas ni focos de condensación. Nódulo pulmonar calcificado de 6 mm en la língula, sin cambios. El compromiso intersiticial pulmonar ha aumentado al comparar con el primer control de mayo del 2010, observandose mas bronquiectasias por tracción, lo que posiblemente indica desarrollo de fibrosis. No se observa panal. Tráquea y bronquios fuentes de trayecto y calibre conservado, permeables. Corazón de tamaño normal. Grandes vasos de calibre normal. Leve ateromatosis cálcica aorto-coronaria. No se observan linfonodos mediastínicos, hiliares ni axilares mayores de 10 mm. No hay signos de derrame pleural. No se evidencian lesiones óseas.
Impresión diagnóstica: ¿toxicidad a drogas? .